Informe de TC de tórax
Antecedentes: Neumonía, neutropenia. Última tomografía del 25 de abril de 2018.
Descripción de hallazgos: Vía aérea principal permeable, con escasas secreciones en el lumen de la tráquea. No se observa focos de condensación. Moderado derrame pleural derecho, menor que en examen previo y laminar a izquierda. Discreto engrosamiento septal liso basal derecho. No se observa nódulos sospechosos. Algunos quistes pulmonares aislados bilaterales, inespecíficos. Grandes vasos mediastínicos de calibre conservado. Catéter yugular derecho con extremo distal en vena cava superior. Corazón de tamaño normal, no se observa derrame pericárdico. Linfonodos paratraqueales superiores e inferiores derechos, paracardíacos derechos, paraaórticos izquierdos y axilares bilaterales aumentados de tamaño hasta 19 mm en la región axilar izquierda, de similar tamaño. No se observa lesiones óseas destructivas. Hepatoesplenomegalia. Masa hipodensa mal delimitada en el hilio hepático, descrita tomografías previas. Líquido laminar perihepático.
Impresión diagnóstica: Moderado derrame pleural derecho y laminar izquierdo. Adenopatías mediastínicas y axilares bilaterales.